Informe de TC de tórax

Hallazgos:
Examen técnicamente adecuado, con buena opacificación de la arteria pulmonar y sus ramas. No se observan defectos de llene en árbol arterial pulmonar compatible con trombos. Tronco de la arteria pulmonar de 22 mm de diámetro. Cámaras cardíacas de tamaño conservado, con relación VD - VI menor a 1. Grandes vasos mediastínicos de calibre y trayecto conservado. Múltiples placas de ateroma calcificadas aórticas y en vasos supraaórticos. Pequeña placa calcificada valvular aórtica. No se observan linfonodos mediastínicos aumentados de tamaño. Superficies pleurales y percardio sin alteraciones. Leve engrosamiento parietal de bronquios segmentarios y subsegmentarios basales bilaterales mayor a derecha, asociado a algunos sitios de impactación mucosa mayor hacia el segmento basal posterior derecho. Resto del árbol traqueo bronquial principal permeable. Atelectasias subsegmentarias basales bilaterales. Mínimo enfisema paraseptal en predominio de lóbulos superiores. Opacidades reticulares bibasales posteriores que pueden estar en el contexto de hipoinsuflación. No se observan imágenes de condensación ni nódulos. Cambios degenerativos de columna torácica.

Impresión diagnóstica:
Examen sin evidencia de tromboembolismo pulmonar. Ateromatosis cálcica aórtica y de vasos supraaórticos. Impactacion mucosa y cambios inflamatorios bronquiales, especialmente en LID.